Hallazgos: Masa perihiliar derecha de contornos irregulares y realce heterogéneo, que mide 53 x 66 x 75 mm. Esta lesión comprime el bronquio principal, lobar superior y segmentario anterior derechos, asociándose a la presencia de bandas atelectasicas subsegmentarias a este nivel. También compromete la rama lobar superior de la arteria pulmonar derecha, lo que genera trombosis de comprometen sus ramas segmentarias, que se acompañan focos de condensación y vidrio esmerilado periféricos en el lóbulo superior derecho. Esta masa invade el mediastino adyacente a través del hilio ipsilateral, comprimiendo la vena cava superior en forma significativa y contactando la aorta ascendente, con la que impresiona mantener un fino plano adiposo de clivaje. Lesiones nodulares de hasta 5 mm, distribuidas en el LSD, algunas de ellas rodeadas de un halo en vidrio esmerilado. Lesión cavitada de contornos irregulares y nodularidad , de 20 x 14 x 16 mm, en la periferia del segmento superior del LID. Opacidades en vidrio esmerilado del LID, asociado a disminución de su volumen y ascenso del hemidiafragma ipsilateral. Enfisema paraseptal bilateral de predominio superior. Corazón de tamaño normal. Relación VD/VI menor a 1. No se observa derrame pericárdico. Grandes vasos mediastínicos de trayecto y calibre normales. Extenso compromiso ateromatoso calcificado aórtico, con presencia de placas ulceradas distribuidas a lo largo de toda la aorta torácica. Ateromatosis calcificada de sus ramas coronarias y tronco supraaórticos. Algunos conglomerados adenopaticos paratraqueales derechos de 36 x 17 x 21 mm., subcarinales de 19 mm. asociados a cambios de atenuación del tejido adiposo mediastínico. Linfonodos paratraqueales izquierdos y aortopulmonares de hasta 7 mm. No se observa derrame pleural. Esqueleto torácico sin lesiones óseas destructivas. Signos de daño hepático crónico.
Impresión diagnóstica: Masa perihiliar superior derecha de aspecto neoplásico, con compromiso bronquial y vascular ipsilateral e invasión del mediastino paratraqueal derecho y subcarinal. Lesiones nodulares del LSD y cavitada del segmento superior del LID sugerentes de compromiso neoplásico secundario. Adenopatías mediastínicas. Enfisema paraseptal pulmonar bilateral. Extensa ateromatosis aortocoronaria, con placas complejas difusas. Signos de daño hepático crónico